Hallazgos: Árbol tráqueo-bronquial principal permeable. Pequeñas bronquiectasias cilíndricas en el lóbulo medio y en la língula, algunas de ellas con impactación mucosa. Traqueocele derecho. Pulmones bien insuflados, sin imágenes de condensación ni nódulos. No se observa derrame pleural. Corazón de tamaño normal. Pericardio sin alteraciones. Grandes vasos mediastínicos de trayecto y calibre normal. No se observa linfonodos mediastínicos aumentados de tamaño. Masa de densidad adiposo bajo la fascia superficial del plano subcutáneo de la pared torácica dorsal izquierda, homogénea y de bordes bien definidos que contacta los músculos infraespinoso y dorsal ancho, mide 125 x 128 x 56 mm en sus diámetros anteroposterior, transverso y longitudinal respectivamente.
Impresión: Lesión de estirpe lipomatosa en la pared torácica izquierda. Pequeñas bronquiectasias bilaterales.